TC de tórax

Antecedentes:
Cáncer de mama izquierda, estudio de etapificación.

Hallazgos:
Tráquea y bronquios de calibre normal, permeables. Nódulo sólido de 4 mm en língula. No se identifica áreas de condensación. Superficies pleurales lisas, no se observa derrame. Corazón de tamaño normal. Arteria pulmonar y aorta de calibre y trayecto normales. No se identifica adenopatías mediastínicas. Adenopatía retropectoral izquierda de 16 mm. No se observa adenopatías mediastínicas, hiliares ni axilares. No se identifica lesiones óseas destructivas. Nódulo sólido en el espesor glandular mamario izquierdo de 14 mm, que probablemente corresponda a la lesión mencionada en los antecedentes clínicos. Presencia de tejido tímico en mediastino anterior, posiblemente por hiperplasia.

Impresión diagnóstica:
Adenopatía retropectoral izquierda. Pequeño nódulo lingular, de naturaleza indeterminada.